TOMOGRAFÍA COMPUTADA DE TÓRAX

HALLAZGOS:
Árbol traqueobronquial principal permeable. Múltiples opacidades nodulares de hasta 6 mm con distribución al azar en ambos campos pulmonares. No se observan focos de condensación. Superficies pleurales y pericardio sin alteraciones. Corazón de tamaño normal. Grandes vasos mediastínicos de trayecto y calibre normal. Leve ateromatosis aórtica y de arterias coronarias. Linfonodos mediastínicos de tamaño normal. Esqueleto torácico sin lesiones traumáticas ni infiltrativas evidentes. En imágenes de abdomen superior se observa colelitiasis.

IMPRESIÓN DIAGNÓSTICA:
Nódulos pulmonares bilaterales de naturaleza indeterminada, por su número y distribución considerar implantes secundarios. Leve ateromatosis aórtica y de arterias coronarias. Colelitiasis.